TC de tórax

Antecedentes clínicos:
Síndrome linfoproliferativo.

Hallazgos:
Árbol traqueobronquial principal permeable. No identifico focos de condensación. Engrosamientos pleuroapicales bilaterales de aspecto cicatricial. Escasas opacidades nodulares en vidrio esmerilado bilaterales en lóbulos superiores y en lóbulos inferiores, los de mayor tamaño de hasta 9 mm (p.ej. en el segmento basal lateral del lóbulo inferior derecho: imagen 244 y en segmento basal lateral del lóbulo inferior izquierdo: imagen 235). Nódulos de 2 y 4 mm con patrón de calcificación benigna en el lóbulo inferior izquierdo. Mínimo enfisema paraseptal. Corazón de tamaño normal. Pericardio sin derrame. Fina calcificación en descendente anterior Tronco arterial pulmonar de calibre normal. Aorta ascendente de calibre normal, con diámetro máximo de 39 mm. Leve dilatación del arco aórtico y de la aorta descendente que miden 32mm y 31 mm de diámetro máximo respectivamente. Superficies pleurales sin alteraciones. Linfonodos mediastínicos, hiliares y axilares de tamaño normal. Linfonodo paraaórtico derecho de 6 mm. Esqueleto torácico sin lesiones agresivas evidentes. Pequeña hernia hiatal por deslizamiento.

Impresión diagnóstica:
Escasas opacidades nodulares en vidrio esmerilado bilaterales, inespecíficas. Pudieran tener un origen inflamatorio infeccioso. Leve enfisema. Ateromatosis coronaria. Leve dilatación del arco y de la aorta descendente. Hernia hiatal.